INFORME DE TC DE TÓRAX

HALLAZGOS:
Árbol traqueobronquial principal permeable. Discreto engrosamiento bronquial bilateral. Foco de condensación del segmento basal medial del lóbulo inferior derecho. Bandas atelectásicas basales derechas. Nódulos pulmonares sólidos bilaterales, dos de 5 mm en ambas regiones apicales, uno de 6 mm en el segmento lateral del lóbulo medio y de 8 mm en el segmento basal posterior del lóbulo inferior izquierdo. Superficies pleurales y pericardio sin alteraciones. Corazón de tamaño normal. Grandes vasos mediastínicos de calibre normal. Adenopatía hiliar derecha de 12 mm. No observo linfonodos mediastínicos aumentados de tamaño. Fracturas del arco posterior de la quinta y sexta costillas del lado derecho. Hemangioma del noveno cuerpo vertebral dorsal.

IMPRESIÓN:
Foco de condensación del lóbulo inferior derecho y leve engrosamiento bronquial bilateral de origen inflamatorio infeccioso. Nódulos pulmonares sólidos bilaterales, de naturaleza indeterminada. Se sugiere controlar. infeccioso. Se sugiere controlar. Fracturas costales del lado derecho según lo descrito. Adenopatía hiliar derecha. Bandas atelectásicas basales derechas.